TC DE TÓRAX
HALLAZGOS: Arbol tráqueo bronquial principal permeable. Tenues opacidades en vidrio esmerilado, mal definidas y parchadas de predominio central y peribronco-vascular, de naturaleza inespecífica. No se observa focos de condensación ni nódulos de aspecto sospechoso. Opacidad ovalada en relación a la cisura menor, con aspecto de linfonodo intrapulmonar. Atelectasia subsegmentarias bibasales. No se observa derrame pleural ni pericárdico. Vasos mediastínicos de calibre normal con placas ateromatosas cálcicas marginales de aorta torácica. Cámaras cardíacas de tamaño normal. Algunas calcificaciones de válvula aórtica. Catéter venoso central derecho con extremo inferior en aurícula derecha. No se observan linfonodos mediastínicos aumentados de tamaño. Esqueleto óseo sin alteraciones relevantes.
IMPRESIÓN: Tenues opacidades pulmonares bilaterales en vidrio esmerilado, de naturaleza inespecífica que podrían estar en contexto de focos de hemorragia pulmonar así como también en el contexto inflamatorio infeccioso. Atelectasias bibasales. Ateromatosis aórtica. Calcificaciones de válvula aórtica.